Tomografía computada de tórax
Hallazgos: Se obtiene adecuada opacificación de la arteria pulmonar y sus ramas principales, identificando defectos de llene en ramas de la arteria pulmonar para el segmento anterior del lóbulo superior derecho y segmentos medial y lateral del lóbulo medio. Corazón de tamaño normal, con relación VD / VI menor de 1. Tronco de la arteria pulmonar de calibre normal, mide 27mm. Vía aérea central permeable. Secreciones traqueales bajas y engrosamiento bronquial. Han aumentado significativamente las opacidades en vidrio esmerilado bilateral, particularmente el compromiso de los lóbulos lóbulo superior derecho, lóbulo medio y língula. Vidrio esmerilado hacia el aspecto posterior del parénquima insuflado de ambos lóbulos inferiores, sin cambios significativos. Moderado derrame pleural bilateral, con densidad líquida, sin signos de loculación y asociado algunas atelectasias, similar respecto al estudio previo. Corazón de tamaño normal. Mínimo líquido pericárdico. Aorta torácica de calibre normal, sin alteraciones parietales significativas. Catéter venoso epicutáneo derecho con extremo distal en unión cavo-atrial. Grandes adenopatías retrocrurales bilaterales, cervical baja izquierda y epipericárdica derecha sin cambios. Pequeñas adenopatías paratraqueal derecha y en cadena mamaria interna derecha estables. Lesión de aspecto agresivo en manubrio esternal, sin cambios. El resto del estudio no muestra nuevos hallazgos.
Impresión diagnóstica: Tromboembolismo pulmonar de ramas segmentarias del pulmón derecho de aspecto reciente, sin signos tomográficos de sobrecarga ventricular derecha. Aumento significativo de las opacidades en vidrio esmerilado bilateral de aspecto inflamatorio infeccioso. Moderado derrame pleural bilateral Adenopatías cervicales bajas, mediastínicas y retrocrurales sin cambios.